TOMOGRAFÍA COMPUTADA DE TÓRAX
DESCRIPCIÓN DE HALLAZGOS: Tráquea y bronquios principales permeables y de calibre normal. En el parénquima pulmonar se observa leve dilatación bronquial cilíndrica aislada en lóbulos superiores. Cambios cicatriciales focales en el segmento antero medial del lóbulo inferior derecho, con dilatación bronquial y opacidades lineales a este nivel. No se visualizan focos de condensación ni nódulos. En el mediastino se observa un nódulo por detrás del cuerpo esternal e inmediatamente sobre la vena innominada, que mide 1.9 cm. La región paratraqueal e hiliar derecha se observa mal definida, con aumento de densidad del tejido adiposo. Podrís existir una adenopatía a este nivel. Grandes vasos de configuración y calibre normal. Ateromatosis aórtica y de arterias coronarias. Calcificaciones en el anillo valvular aórtico. Corazón de tamaño normal. Esófago sin alteración. Fracturas costales derechas, con signos reparativos en evolución. Pequeño cálculo renal izquierdo.
IMPRESIÓN: Leve bronquiectasias de lóbulos superiores. Cambios cicatriciales en el lóbulo inferior derecho. Fracturas costales derechas. Nódulo mediastínico de 1.9 cm de diámetro, que puede corresponder a una adenopatía. No puedo descartar la presencia de adenopatías en el mediastino medio. Se sugiere considerar el uso de contraste EV Ateromatosis aórtica y de arterias coronarias.